HALLAZGOS:
Examen limitado por artefacto por movimiento respiratorio y adquisición en espiración. Árbol traqueo-bronquial principal permeable. Pulmones hipoinsuflados, sin focos de condensación ni nódulos sospechoso. Tenues áreas de vidrio esmerilado perihiliares, que podrían ser de origen hipoventilatorio. Atelectasia del lóbulo inferior derecho y parcial del LII. Moderado derrame pleural a derecha y leve a izquierda. Corazón de tamaño normal. Pericardio sin alteraciones. Calcificación del anillo mitral. La vena pulmonar del lóbulo superior derecho presenta un drenaje anómalo, desembocando en el aspecto posterior de la vena cava superior. Restantes vasos mediastínicos de trayecto y calibre normales. Ateromatosis calcificada aórtica y de vasos supraaórticos. Linfonodos paratraqueal superior derecho y paracardíaco izquierdo de 10 mm. Adenopatía cervical izquierda de 15 mm. Esqueleto torácico sin lesiones traumáticas ni infiltrativas evidentes. Escoliosis dorsal de convexidad derecha. Catéter yugular derecho con extremo distal en vena cava superior. Sonda enteral con extremo distal en esófago medio, ya que presenta un loop en el esófago distal.

IMPRESIÓN:
Derrame pleural bilateral mayor a derecha. Atelectasia del lóbulo inferior derecho y parcial del lóbulo inferior izquierdo. Drenaje venoso pulmonar anómalo parcial derecho. Ateromatosis aórtica y de vasos supraaórticos. Adenopatías cervical inferior izquierda y mediastínicas. Sonda enteral mal posicionada.